Tomografía computada de tórax
Descripción de hallazgos: Tráquea y bronquios fuentes permeables, de calibre normal. No se observa condensación, derrame pleural, nódulos ni neumotórax. No se observa linfonodos mediastínicos mayores de 10 mm. Corazón de tamaño normal. Sin derrame pericárdico. Calcificación en el anillo mitral. Calcificaciones en arterias coronarias. Grandes vasos mediastínicos de trayecto y calibre normal. Ateromatosis calcificada en aorta y vasos supraaórticos. Esqueleto torácico sin lesiones destructivas. Espondilosis columna dorsal. Nódulo tiroideo izquierdo hipodenso, con tabiques y calcificaciones, mide 25 x 20 mm. Otro nódulos hipodenso en el lóbulo tiroideo derecho, de 6 mm.
Impresión: Estudio sin hallazgos sugerentes de diseminación. Nódulos tiroideos. Ateromatosis aórtica y coronaria.